HALLAZGOS: Tráquea y bronquios permeables. Persiste una pequeña imagen nodular subsólida del lóbulo superior derecho sin variaciones. Ha aparecido un pequeño nódulo de 3 mm en el lóbulo superior derecho (imagen 124), uno de 3 mm en el lóbulo superior izquierdo (imagen 81) y otro de 5 mm en el lóbulo superior izquierdo (imagen 103). Presentan tenue vidrio esmerilado adyacente. No se observan focos de condensación. Placas pleurales bilaterales. No se observa derrame pleural. Aorta torácica y arteria pulmonar de calibre conservado. Corazón sin variaciones. No se observan evidentes imágenes de de tromboembolismo pulmonar. Estenosis de vena yugular interna izquierda. Linfonodos hiliares o mediastínicos de tamaño normal. No se observan adenopatías cervicales inferiores y/o axilares. Estructura ósea sin lesiones.
IMPRESIÓN: Aparición de pequeños nódulos pulmonares en lóbulos superiores, posiblemente inflamatorios.